Tomografía computada de tórax
Hallazgos: Vía aérea principal permeable. Pequeño divertículo traqueal posterolateral derecho. Opacidades en vidrio esmerilado bilaterales de distribución subpleural y peribroncovascular en los lóbulos inferiores, medio y língula, con algunas áreas de relativo respeto subpleural y pequeño foco de condensación subpleural en el segmento basal posterior del lóbulo inferior izquierdo. No se observa panalización. Pequeño nódulo calcificado del segmento superior del lóbulo inferior izquierdo, benigno. No se observa derrame pleural ni neumotórax. Corazón de tamaño normal. Mínimo engrosamiento y líquido del pericardio. Grandes vasos mediastínicos de calibre y trayecto normal. Origen común de la arteria carótida izquierda y del tronco braquiocefálico, como variante anatómica. No se observan linfonodos mayores de 10 mm. Esqueleto torácico sin lesiones traumáticas ni destructivas. Colecistolitiasis.
Impresión: Enfermedad pulmonar difusa con predominio de vidrio esmerilado, con patrón de neumonía intersticial no específica (NSIP). Pequeño foco de condensación basal izquierdo, pudiera corresponder a un foco de neumonía organizada. Colelitiasis.